Hallazgos: Árbol traqueo-bronquial principal permeable, con algunos tapones mucosos en la periferia. Pulmones poco insuflados, presenta septos interlobulillares gruesos, nodulares, engrosamiento del intersticio axial y múltiples focos de relleno alveolar, tanto peribroncovasculares como periféricos, de predominio hacia los lóbulos inferiores, algunos de ellos nodulares. Un nódulo delimitado en el lóbulo inferior derecho de 8 mm (imagen 108). Leve derrame pleural bilateral, mayor a izquierda, de densidad liquida, no tabicada. Corazón de tamaño normal. No se observa derrame pericárdico. Tronco de la arteria pulmonar dilatado a 32 mm. Resto de los grandes vasos mediastínicos de trayecto y calibre conservados. Adenopatía mediastínica paraaórtica de 11 mm, para hiliar derecha de 10 mm, numerosos linfonodos subcarinales e hiliares bilaterales que no superan los 10 mm. Esqueleto torácico sin lesiones traumáticas ni infiltrativas
Impresión: Hallazgos a nivel pulmonar impresionan corresponder a implantes secundarios, con patrón de linfangitis carcinomatosa, adenopatías mediastínicas en este contexto. Signos de hipertensión pulmonar. Leve derrame pleural bilateral, mayor a izquierda